INFORME DE TC DE TÓRAX
HALLAZGOS: Tráquea y bronquios principales permeables. Engrosamiento bronquial difuso. Resolución de los nódulos en vidrio esmerilado de los lóbulos superior derecho y medio que se controlan. No se observan focos de condensación ni nódulos pulmonares sospechosos.n Leve del engrosamiento septal difuso, de aspecto congestivo. Bandas atelectásicas bilaterales sin cambios. Disminución del derrame pleural bilateral con componente intracisural a izquierda, siendo actualmente leve Calcificaciones lineales pleurales izquierdas, sin cambios Mínimo líquido pericárdico. Cardiomegalia con dilatación biauricular. Grandes vasos mediastínicos y troncos supraaórticos sin cambios. No se identifican adenopatías. Signos de daño hepático crónico y lesiones hipodensas sin cambios. Resto del estudio sin nuevos hallazgos.
IMPRESIÓN: Resolución de los nódulos pulmonares que se controlan. Cardiomegalia, con signos de crecimiento biatrial. Signos de congestión pulmonar que han aumentado levemente. Disminución del derrame pleural bilateral.